Informe de TC de tórax

Descripción de hallazgos:
Pulmones poco insuflados, atelectasia pasiva compresiva en segmentos basales de lóbulos inferiores. En ambos lóbulos inferiores hay áreas de menor atenuación, asociado a engrosamiento de las paredes bronquiales, con aspecto de atrapamiento aéreo. Leve derrame pleural bilateral, laminar. No hay adenopatías hiliares ni mediastínicas. Aorta torácica elongada y tortuosa. Ganglios calcificados en la región subcarinal. No se demostró nódulos o masas pulmonares.

Impresión diagnóstica:
Leve derrame pleural bilateral. Signos de enfermedad de la vía aérea con patrón de bronquiolitis obliterativa. Atelectasia bibasal.